TOMOGRAFÍA COMPUTADA DE TÓRAX
HALLAZGOS: Árbol traqueobronquial principal permeable. Leve engrosamiento bronquial bilateral. No se observan focos de condensación ni han aparecido nódulos sospechosos. Tenues opacidades en vidrio esmerilado en ambos lóbulos superiores y lóbulo medio, sin cambios respecto a estudio previo. No se observa derrame pleural ni pericardico. Corazón de tamaño normal. Grandes vasos mediastínicos de calibre conservado. Leve ateromatosis aortica. Reservorio de quimioterapia en región pectoral izquierda con extremo distal de catéter en vena cava superior. No se observan linfonodos mediastínicos mayores de 10 mm. En el esqueleto torácico no se observan lesiones óseas destructivas. Nódulo tiroideo derecho de similar tamaño.
IMPRESIÓN: Examen sin evidencias de diseminación torácica. Signos de bronquiolitis respiratoria asociada a habito tabáquico. Ateromatosis aortica leve. Nódulo tiroideo derecho.